Informe de TC de tórax
Hallazgos: Se logra adecuado contraste a nivel de arteria pulmonar y sus ramas segmentarias. Se identifican defectos de llenado a nivel de las arterias pulmonares para los segmentos anterior del LSD, lóbulo medio, segmento superior y lateral basal del lóbulo inferior derecho. Arteria pulmonar de calibre normal, mide hasta 27 mm de diámetro maximo. La relación ventrículo derecho - ventrículo izquierdo es menor a 1 y no se observa desviación del tabique interventricular hacia la izquierda. Aorta torácica, troncos arteriales supra aórticos y arteria pulmonar de calibre normales y permeables. Corazón de tamaño normal, sin derrame pericardico. Árbol tráqueo-bronquial principal de calibre normal y permeable. Pulmones bien insuflados, sin condensación ni nódulos. No hay derrame pleural ni neumotórax. No se observa linfonodos mediastínicos mayores a 10 mm.
Impresión diagnóstica: Signos de tromboembolismo pulmonar con compromiso de los segmentos anterior del LSD, lóbulo medio, segmentos superior y lateral basal del LID, sin signos de sobrecarga ventricular.